Informe de TC de tórax

Hallazgos:
Árbol traqueo-bronquial principal permeable. Opacidades en vidrio esmerilado difusas en ambos campos pulmonares de distribución predominantemente peribroncovascular, asociado engrosamiento septal liso, preferentemente hacia los lóbulos superiores, en patrón en”crazy paving”. Algunas opacidades de relleno alveolar peribroncovasculares en el segmento anterior de lóbulo superior derecho y en menor medida en el segmento apicoposterior del lóbulo superior izquierdo. Derrame pleural bilateral, leve a izquierda y moderado a derecha. Pericardio sin alteraciones. Corazón de tamaño normal. Dilatación del tronco de la arteria pulmonar, mide 33 mm de diámetro. Resto de los grandes vasos mediastínicos de trayecto y calibre normales. Placas de ateroma calcificadas en aorta y troncos supraaórticos. Calcificaciones en el anillo valvular mitral. Adenopatías mediastínicas paratraqueales derechas, subcarinales y en ventana aortopulmonar de hasta 16 x 9 mm. Esqueleto torácico sin lesiones destructivas ni infiltrativas evidentes. Leve dilatación del esófago torácico. Colecistolitiasis.

Impresión:
Opacidades en vidrio esmerilado difusas asociadas a leve engrosamiento septal liso de predominio en lóbulos superiores y focos de relleno alveolar bilaterales. Considerar en el diagnóstico diferencial compromiso inflamatorio - infeccioso o una enfermedad pulmonar eosinofílica. Una neumonitis por hipersensibilidad subaguda o reacción a drogas parecen menos probables. Derrame pleural bilateral, leve izquierda moderada a derecha. Dilatación del tronco de la arteria pulmonar. Adenopatías mediastínicas. Colecistolitiasis.